TC DE TÓRAX

HALLAZGOS:
Examen técnicamente adecuado, con buena opacificación de la arteria pulmonar y sus ramas. No se observan defectos de llene en el árbol arterial pulmonar compatibles con trombos. Tronco de la arteria pulmonar de 23 mm de diámetro. Cámaras cardiacas de tamaño conservado, con relación VD/VI < 1. Grandes vasos mediastínicos sin alteraciones. No se observan linfonodos mediastínicos aumentados de tamaño. Superficies pleurales y pericardio sin alteraciones. Árbol traqueo-bronquial principal permeable. Pulmones adecuadamente insuflados, con múltiples imágenes de relleno alveolar parcheados, con areas de opacidad en vidrio esmerilado y algunos nódulos centrolobulillares, bilaterales, de predominio central, con relativo respeto de ápices, periferia y ángulos costofrénicos. Esqueleto torácico sin lesiones traumáticas ni infiltrativas evidentes. Moderada cantidad de líquido libre peritoneal.

IMPRESIÓN:
Examen sin evidencias de tromboembolismo pulmonar. Focos de opacidad de relleno alveolar bilaterales que impresionan corresponder a una hemorragia alveolar difusa como primera posibilidad. Se sugiere controlar. Moderada cantidad de líquido libre peritoneal, que puede estar en contexto de peritoneodiálisis.